Tomografía computada de tórax
Descripción de hallazgos: Artefacto de movimiento respiratorio. Tráquea permeable. Ocupación por contenido hipodenso del bronquio lobar y bronquios distales del LLI. Opacidades parcheadas en vidrio esmerilado bilaterales mayor a derecha con leve predominio peribroncovascular. No se observan nódulos mayores de 5 mm. Derrame pleural bilateral leve a derecha y laminar a izquierda. Atelectasia parcial del LID y casi completa del LII. Vena yugular interna derecha dilatada con defecto de llene excéntrico, de leve menor tamaño que en examen previo. Corazón sin cambios. Tronco de la arteria pulmonar dilatada hasta 34 mm. Resto de los grandes vasos mediastínicos sin cambios. Linfonodos paratraqueales inferiores derechos e hiliares bilaterales de hasta 10 mm. Pig tail de drenaje pleural izquierdo, con extremo a nivel de la base ipsilateral. Se han retirado los drenajes mediastínicos y pleural derecho. Mínima cantidad de líquido libre en mediastino anterior. Catéter venoso central izquierdo con extremo situado en aurícula derecha. Sonda enteral con extremo distal en situación infradiaframática. Cambios post quirúrgicos con esternotomía con suturas continuas. Alteración de la densidad del esqueleto, posiblemente por hiperparatiroidismo en contexto de nefropatía crónica.
Impresión: Derrame pleural derecho leve y laminar izquierdo. Atelectasia del lóbulo inferior izquierdo con signos de obstrucción bronquial. Opacidades parcheadas en vidrio esmerilado pulmonares bilaterales, inespecíficas. Trombosis de la vena yugular interna derecha.